Hallazgos:
Masa pulmonar derecha central de 54 x 39 x 50 mm que oblitera por completo el bronquio lobar superior derecho, determinando atelectasia del mismo. Además contacta y desplazada la tráquea en su porción distal sin signos categóricos de infiltración No se observan nódulos sólidos sospechosos. Algunos nódulos centrolobulillares con opacidad en vidrio esmerilado predominantemente en el segmento medial del lóbulo medio y segmentos basal medial, basal anterior del lóbulo inferior derecho. No se observan defectos de llene en el árbol arterial pulmonar compatibles con trombos. Tronco de la arteria pulmonar de 26 mm de diámetro. Corazón de tamaño normal, con relación VD/VI < 1. Ateromatosis coronaria. Grandes vasos mediastínicos de calibre conservados. Placas ateromatosas calcificadas aórticas y en los vasos supraaórticos. Superficies pleurales y del pericardio sin alteraciones. Adenopatías patratraqueales inferiores derechas. Esqueleto torácico sin lesiones traumáticas ni destructivas. Cambios degenerativos dorsolumbares. Pequeño bocio intratorácico.

Impresión:
Lesión de aspecto neoplásico pulmonar derecha con obliteración total del bronquio lobar superior derecho que determina atelectasia del mismo. Adenopatías mediastínicas paratraqueales inferiores derechas. Nódulos centrolobulillares en vidrio esmerilado en el lóbulo medio e inferior derechos, sugerentes de bronquiolitis respiratoria, controlar. Ateromatosis aórtica de vasos supraaórticos y coronaria. No se observan signos de tromboembolia pulmonar.